DESCRIPCIÓN DE HALLAZGOS: Arbol tráqueo bronquial principal permeable. Opacidades lineales y reticulares de distribución difusa, tanto peribronquio-vasculare como periferica, sin gradiente apical no asociado a bronquiolectasias ni panal. Algunos lóbulos híperlúcidos en segmento en lóbulo superior derecho. Dos nódulos sólidos adosados uno de 8 mm. ubicado en segmento basal posterior derecho y otro de 7 mm. en segmento anterior de lóbulo superior derecho. No se observa derrame pleural. Grandes vasos mediastínicos son de calibre y trayecto normal. Aorta ascendente mide 32 mm., ascendente 23 mm. y el tronco de la arteria pulmonar 26 mm. Corazón de tamaño conservado. Linfonodos mediastínicos de tamaño normal. Esqueleto óseo con cambios degenerativos iniciales en cuerpos vertebrales dorsales. Esteatosis hepática.
IMPRESIÓN: Fibrosis pulmonar de patrón no consistente con UIP. Nódulos pulmonares de aspecto benigno. Esteatosis hepática.